Hallazgos:
Árbol tráqueo-bronquial principal permeable. Lobectomía superior derecha. Grandes vasos mediastínicos de trayecto y calibre normal. Calcificaciones parietales aórticas Pulmones bien insuflados. Opacidad nodular en el núcleo del lóbulo medio adyacente a la cisura, a la altura del cayado de la ácigos, de 19x13 mm,homogénea, con broncograma aéreo. En ambos pulmones se observa algunos nódulos menores de 2 mm de diámetro, no calcificados. No se observa derrame pleural. Linfonodos mediastínicos, uno paratraqueal derecho de 18 mm. Corazón de tamaño normal.

Impresión diagnóstica:
Nódulo pulmonar de lóbulo derecho. No es posible precisar si corresponde a un foco inflamatorio/infeccioso o a recidiva.